TC de tórax
Descripción de hallazgos: Árbol tráqueo-bronquial principal permeable. Grandes vasos mediastínicos de trayecto y calibre normal. Placas de ateroma calcificado aortico-coronarios. En mediastino anterior se observa pequeña cantidad de contenido líquido que mide aproximadamente 22 x 21 mm. Se observa retículo intralobulillar, asociado a bronquiolectasias periféricas de predominio basal bilateral y algunas bronquiectasias del segmento lateral del lóbulo medio. No se observan imágenes de panalización. Foco de vidrio esmerilado en el segmento apical del lóbulo superior derecho de origen inespecífico. Moderado enfisema paraseptal y de menor cuantía centrolobulillar de predominio apical en los lóbulos superiores. Derrame pleural pleural bilateral, leve a derecha y severo a izquierda, asociado a una atelectasia pasiva del LII. No se observa linfonodos mediastínicos aumentados de tamaño. Corazón de tamaño aumentado. Esqueleto óseo sin lesiones de aspecto agresivo. Fractura costal derecho con signos de consolidación en evolución. Alambres de esternotomía alineados y continuos.
Impresión: Enfermedad pulmonar difusa fibrótica de probable patrón UIP. Moderado enfisema pulmonar. Derrame pleural bilateral, de mayor cuantía a izquierda asociada a atelectasia pasiva del LLI. Ateromatosis aortico-coronario.